TC de tórax

Hallazgos:
Árbol tráqueo-bronquial principal permeable, de calibre conservado. Grandes vasos mediastínicos de trayecto y calibre normales. Pulmones bien insuflados, con aumento de la densidad de aspecto reticular en la periferia de los lóbulos inferiores en forma bilateral, mayor a derecha, y bronquiolectasias por tracción. Banda parenquimatosa periférica plana en segmento basal lateral del lóbulo inferior izquierdo, y otras mas pequeñas basal posterior y anteromedial, probablemente cicatriciales. No se observa derrame pleural. Placa pleural calcificada en cúpula diafragmática izquierda. No se observa linfonodos mediastínicos aumentados de tamaño. Corazón de tamaño normal.

Impresión diagnóstica:
Signos de enfermedad pulmonar difusa con elementos de fibrosis en ambos lóbulos inferiores, asociada a placa pleural calcificada, lo que puede estar en contexto de enfermedad pulmonar por asbesto.